DESCRIPCIÓN DE HALLAZGOS:
Árbol traqueo bronquial principal permeable. Ascenso gástrico con lumen opacificado parcialmente, no identificando filtración del medio hacia el mediastino. Atelectásias bibasales en los lóbulo inferiores. Opacidades en vidrio esmerilado, en el lóbulo superior izquierdo, inespecífica. No se identifican nódulos pulmonares mayores a 10 mm. La colección pleural derecha, con densidad líquido y aire impresiona de menor volumen, sin embargo se ha complicado con algunas loculaciones, la mayor ubicado en el lóbulo inferior. Se ha instalado un tubo de drenaje pleural con extremo distal en cavidad pleural posterior derecha y se mantiene el drenaje in situ en la cavidad pleural anterior derecha. Menor cuantía del neumotórax apical derecho. Ha aumentado el derrame pleural izquierdo de moderada cuantía, sin signos de complicación. Se ha instalado un drenaje tipo Jackson Pratt, con extremo proximal por la región superior lateral izquierda, con extremo distal en el lecho quirúrgico. Leve aumento de atenuación del tejido adiposo del mediastino medio con mínima cantidad liquido, sin colecciones delimitadas. Corazón de tamaño normal, sin derrame pericárdico. Grandes vasos mediastínicos de trayecto y calibre conservado. Catéteres venosos centrales yugulares derechos, uno con extremo distal vena cava superior y en el otro en la aurícula derecha. No se observan linfonodos mediastínicos aumentados de tamaño. Sonda enteral con extremo distal en duodeno. Menor enfisema de las partes blandas cervico torácica bilateral Esqueleto torácico sin lesiones traumáticas ni infiltrativas evidentes.

IMPRESIÓN DIAGNÓSTICA:
Hidroneumotorax derecho loculado. Derrame pleural izquierdo de moderada cuantía, sin signos de complicación. No hay evidencias de filtración del medio de contraste en la anastomosis. Enfisema de partes blandas de moderada cuantía, en regresión.